Descripción de hallazgos: Defecto diafragmático anterior con ascenso hacia el tórax de tejido adiposo y asas de colon transverso, sin signos de complicación. Árbol traqueo-bronquial principal permeable. Leve enfisema centroacinar y paraseptal bilateral, de predominio en lóbulos superiores mayor a derecha. No se observan imágenes de condensación ni nódulos sospechosos. Opacidades lineales irregulares subpleurales bibasales. Superficies pleurales y pericardio sin alteraciones. Corazón de tamaño normal. Grandes vasos mediastínicos de trayecto y calibre normales. No se observan linfonodos mediastínicos aumentados de tamaño. Espondilosis dorsolumbar. Esqueleto torácico sin lesiones traumáticas ni infiltrativas evidentes. Tiroides aumentada de tamaño, con dos nódulos hipodensos de hasta 7 mm, en el lóbulo tiroideo izquierdo.
Impresión diagnóstica: Examen sin hallazgos sugerentes de infección por COVID-19. Leve enfisema centroacinar y paraseptal bilateral. Hernia de Morgani, sin signos de complicación. Bocio con nódulos hipodensos en el lóbulo tiroideo izquierdo. Espondilosis dorsolumbar.